TC de tórax
Hallazgos: Tráquea y bronquios permeables, de calibre normal. Signos de fibrosis pulmonar de predominio basal y periférico con algunos focos de atrapamiento aéreo en los lóbulos superiores. Aumento de densidad con aspecto de una condensación en relación a un quiste de mayor tamaño en el lóbulo inferior derecho, este último de 2.9 cm, que puede corresponder a un foco de neumonia. No se observa derrame pleural. Aumento de calibre del tronco de la arteria pulmonar (32 mm). Corazón aumentado de tamaño. Placa de ateroma calcificada en la pared aórtica y en arterias coronarias. Linfonodos mediastínicos aumentados de tamaño de hasta 11 mm de diámetro menor.
Impresión: Hallazgos compatibles con extensa fibrosis pulmonar Foco de relleno alveolar en el lóbulo inferior derecho, en relación a una de las imágenes quísticas en el segmento basal posterior, que sugiere un foco de neumonia a este nivel. Aumento de calibre del tronco de la arteria pulmonar. Arteriosclerosis aórtica y coronaria.